TC DE TÓRAX
HALLAZGOS: Examen límitado por artefactos de movimiento. Árbol traqueo-bronquial principal permeable. Pulmones hipoinsuflados, con focos de condensación bibasales de aspecto atelectásico. Opacidades pulmonares en vidrio esmerilado de aspecto hipoventilatorio. Superficies pleurales y pericardio sin alteraciones. No se identifica neumotórax. Corazón de tamaño normal. Grandes vasos mediastínicos de calibre normales. Elongación aórtica con placas de ateromatosis cálcica. No se observan linfonodos mediastínicos aumentados de tamaño. Esqueleto torácico sin lesiones. Pequeña imagen hipodensa de 3 mm en el lóbulo tiroideo izquierdo.
IMPRESIÓN: Examen sin evidencias de lesiones traumáticas. Focos de condensación bibasales de aspecto atelectásico. Ateromatosis cálcica aórtica. Pequeño nódulo tiroideo izquierdo.